Descripción de hallazgos: En el territorio vascular no se observan defectos de llene que sugieran tromboembolismo. El tronco de la arteria pulmonar mide 23 mm. Corazón de tamaño normal. La relación ventrículo derecho-ventrículo izquierdo es menor de 1. Aorta torácica de trayecto y calibre conservado. Placas de ateroma en el cayado aórtico. Aorta descendente y troncos supraaórticos. Linfonodos hiliares y mediastínicos de tamaño normal. Enfisema pulmonar leve a moderado de predominio en las regiones medias y superiores. Bandas atelectásicas basales bilaterales. No se observan focos de condensación ni nódulos. No se observa derrame pleural.
Impresión diagnóstica: Examen negativo para tromboembolismo pulmonar. Arterioesclerosis aórtica. Bandas atelectásicas bibasales.